Informe de TC de tórax
Antecedentes: Orquiectomía radical izquierda, LALA (-). No se cuenta con tomografías previas.
Hallazgos: Vía aérea principal permeable. Pulmones sin focos de condensación ni nódulos mayores de 5 mm. Superficie pleural lisa, sin derrame. Grandes vasos mediastínicos permeables y de calibre normal. Corazón de tamaño normal, no se observa derrame pericárdico. Linfonodos retrocrurales de hasta 8 mm. Escaso tejido tímico en mediastino anterior, posiblemente hiperplasia. No se observa lesiones óseas infiltrativas.
Impresión: Linfonodos retrocrurales levemente aumentados de tamaño, inespecíficos.